TC de tórax

Descripción de hallazgos:
Árbol traqueo-bronquial principal permeable. No se observa focos de condensación. Pequeños nódulos calcificados bilaterales, benignos. No se observa nódulos sospechosos. Áreas de enfisema paraseptal en los lóbulos superiores, con algunas bulas, la mayor a derecha de 29 mm. No se observa derrame pleural ni pericárdico. Pequeña hernia de Bochdalek izquierda, con protrusión de escaso contenido adiposo, sin signos de complicación. Corazón de tamaño normal. Grandes vasos mediastínicos de trayecto y calibre normal. Linfonodos retrotraqueal de 8 mm. No se observa lesiones óseas traumáticas ni destructivas. Reservorio de quimioterapia en pared torácica anterior izquierda con catéter con extremo distal en vena cava superior.

Impresión diagnóstica:
Pequeña adenopatía retrotraqueal, inespecífica. Enfisema pulmonar.